Informe de TC de tórax
Hallazgos: Vía aérea principal permeable. No se observa focos de condensación. Tenues densidades centrolobulillares mal definidas peribroncovasculares en el segmento lateral del lóbulo medio. Nódulo sólido de 4 mm en el lóbulo medio (imagen 76). Pequeños nódulos subpleurales de 3 mm, también en lóbulo medio (imagen 89 y 97). Pequeño nódulo calcificado en el segmento anterior de lóbulo superior derecho, benigno. Tenue retículo periférico pulmonar basal derecho, inespecífico. No se observa derrame pleural. Grandes vasos mediastínicos permeables y de calibre conservado. No se observa calcificaciones en la aorta ascendente. Corazón de tamaño normal. Algunos linfonodos mediastínicos menores de 10 mm. Hernia hiatal por deslizamiento y discreto engrosamiento parietal del esófago en sus tercios medio y distal, inespecífico.
Impresión: Densidades centrolobulillares en el lóbulo medio que pueden ser de origen inflamatorio - infeccioso. Pequeños nódulos pulmonares derechos de naturaleza indeterminada.